INFORME DE TC DE TÓRAX

HALLAZGOS:
Extenso defecto de llene central que compromete desde la bifurcación del tronco de la arteria pulmonar y se extiende hacia sus ramas principales derecha e izquierda, con mayor carga embólica del árbol arterial del pulmón derecho. En campo pulmonar derecho los trombos se extienden hacia prácticamente todas las ramas lobares y luego comprometen las ramas para los segmentos anterior y posterior del LSD , segmento medial del LM y segmentos superior y basal posterior del LID. En el campo pulmonar izquierdo se extiende hasta el segmento anterior el LSI. Tronco de la arteria pulmonar de calibre normal, mide 26mm Dilatación de la rama derecha de la arteria pulmonar que en su mitad proximal mide 29 mm. Cámaras cardíacas de tamaño conservado, con relación VD/ VI menor de 1. Leve derrame pericárdico. No se observa derrame pleural.. Placas ateromatosas calcificadas aórticas y en vasos supraaórticos. Vía aérea central principal permeable. No identifico focos de condensación ni nódulos pulmonares mayores de 6 mm. Patrón de atenuación inhomogénea del parénquima pulmonar. No identifico adenopatías mediastínicas. Esqueleto torácico sin lesiones agresivas. Cambios degenerativos en columna dorsal, con fractura y acuñamiento anterior de cuerpos vertebrales T5 y T9. Secuelas consolidadas de fracturas en arcos costales anteriores izquierdos.

IMPRESIÓN DIAGNÓSTICA:
Tromboembolismo pulmonar central y segmentario bilateral, de aspecto agudo con significativa carga embólica y dilatación de la arteria pulmonar derecha y sus ramas. Leve derrame pericárdico. Ateromatosis aórtica y de vasos supraaórticos.